TC DE TÓRAX

DESCRIPCIÓN DE HALLAZGOS:
Corazón y vasos mediastino de calibre y trayecto normal, no se demostró adenopatías mediastínicas. No hay derrame pleural ni pericárdico. Tráquea y bronquios principales permeables, pulmones parcialmente insuflados con atelectasia subsegmentaria en segmentos basales de ambos lóbulos inferiores, sin foco de condensación. No se demostró lesiones óseas traumáticas con destructivas.

IMPRESIÓN:
Sin hallazgos de significado patológico.